Tomografía computada de tórax
Hallazgos: Árbol tráqueo-bronquial principal permeable. Persisten las opacidades reticulares intralobulillares asociadas a escasas bronquiolectasias, de distribución principalmente periférica sin un gradiente ápico-basal significativo, similar al estudio de Septiembre. No se observan focos de condensación en este examen. No hay panalización. Corazón de tamaño normal. Persiste derrame pericárdico leve. Placas ateromatosas calcificadas en arco aórtico, arterias coronarias, vasos supra aórticos y de la válvula aórtica. En el cayado aórtico y extendiéndose a la aorta descendente proximal se observa una tenue imagen hipodensa periférica que debe corresponder a la imagen residual de hematoma parietal presente en el estudio septiembre. La aorta descendente proximal ha aumentado de calibre, medía 37 mm y mide 40 mm Arteria pulmonar de calibre normal. Persiste la adenopatía paratraqueal inferior derecha de 12 mm parcialmente calcificada y algunos linfonodos calcificados hiliares derechos. Fracturas de aspecto antiguo de arcos costales anteriores bilaterales.
Impresión: Enfermedad pulmonar intersticial difusa, con algunos elementos de fibrosis, en el contexto de su patología de base, de menor cuantía respecto al examen de Julio. Aumento de calibre de la aorta descendente. Leve derrame pericárdico. Ateromatosis aórtica de vasos supraaórticos y arteria coronaria izquierda. Se sugiere controlar.